Descripción de hallazgos: Árbol traqueo-bronquial principal permeable. Engrosamiento bronquial, algo mayor en lóbulos inferiores. Pulmones sin imágenes de condensación. No se identifican nódulos pulmonares sospechosos. Mínimo enfisema paraseptal. Pequeño nódulo pulmonar de 3 mm en el segmento anterior del LSD (Imagen 177), de morfología triangular, con el aspecto un linfonodo intrapulmonar. Pequeño granuloma calcificado de 2mm en el lóbulo inferior izquierdo (imagen 230). Superficies pleurales y pericardio sin alteraciones. Corazón de tamaño normal. Extensas calcificaciones en vasos coronarios. Aorta de calibre conservado, con placas calcificadas en el plano valvular, en arco y porción descendente. También se identifican escasas placas calcificadas en origen de la arteria subclavia izquierda. Grandes vasos mediastínicos de trayecto y calibre normales. No se observan linfonodos mediastínicos aumentados de tamaño. Esqueleto torácico sin lesiones traumáticas ni destructivas evidentes. Cambios degenerativos de la columna dorsolumbar. En segmentos visualizados del abdomen se identifican escasos divertículos en colon izquierdo, sin signos de complicación actual.
Impresión diagnóstica: Ateromatosis aortocoronaria y de vasos supraaórticos. Mínimo enfisema pulmonar.